HALLAZGOS: Tráquea y bronquios principales permeables. Engrosamiento de las paredes bronquiales bilateral. Cambios cicatriciales y algunas bronquiectasias en la región central del lóbulo superior derecho. No se observa imágenes de condensación. Opacidades parenquimatosas de predominio en los lóbulos superiores y algunos nódulos pulmonares bilaterales, sin variaciones de tamaño respecto a examen previo. Imágenes micronodulares de distribución centrolobulillar en los lóbulos superiores. Enfisema centrolobulillar bilateral. Tenues áreas de fibrosis cortical y bandas parenquimatosas, con leve retracción en los lóbulos superiores mayor a derecha, de aspecto residual. No se observa derrame pleural ni neumotórax. Grandes vasos mediastínicos de calibre conservado, con algunas placas de ateromas parietales aórticas y en troncos supraaórticos. Corazón de tamaño normal. Leve cantidad de líquido pericárdico. Linfonodos mediastínicos de tamaño normal, algunos de ellos calcificados. Esófago algo dilatado, con contenido líquido y gas. Nódulos tiroídeos calcificados bilaterales, con calcificaciones gruesas a izquierda. Pequeño foco esclerótico en el 6to arco costal izquierdo, sin cambios respecto a examen previo.
IMPRESIÓN: Signos inflamatorios bronquiales bilaterales. Nódulos y opacidades nodulares pulmonares bilaterales sin cambios. Enfisema pulmonar. Ateromatosis cálcica aórtica. Nódulos tiroídeos calcificados bilaterales. Leve dilatación esofágica, posiblemente en contexto de esclerodermia.